INFORME DE TC DE TÓRAX

HALLAZGOS:
Adecuado contraste de la arteria pulmonar y sus ramas principales. No se observa defectos de llene sugerentes de trombos. El tronco de la arteria pulmonar se encuentra aumentado de calibre hasta 35 mm, así como la rama derecha de la arteria pulmonar. Corazón aumentado de tamaño, principalmente a expensas de las cavidades izquierdas, siendo la relación VD/VI menor a 1. Grandes vasos mediastínicos de trayecto normales. Placas de ateroma calcificadas en la pared de la aorta. Árbol tráqueo-bronquial principal permeable. Opacidades en vidrio esmerilado perihiliares bilaterales, asociadas a engrosamiento septal y del intersticio axial bilateral. Tenues densidades centrolobulillares bilaterales de predominio periférico. Nódulo subpleural de 3 mm en segmento anterior del lóbulo superior izquierdo. Leve derrame pleural bilateral mayor a derecha. No se observa linfonodos mediastínicos aumentados de tamaño. Marcapasos tricameral con electrodos en AD, VD y VI. Leve aumento de tamaño de la glándula tiroides, con nódulos hipodensos en el lóbulo derecho de hasta 12 mm.

IMPRESIÓN DIAGNÓSTICA:
Examen negativo para tromboembolismo pulmonar. Cardiomegalia y signos de hipertensión pulmonar. Signos de congestión pulmonar de origen cardiogénico. Bocio multinodular.